TC de tórax

Hallazgos:
Arteria pulmonar prominente de hasta 38 mm con adecuada permeabilidad de sus ramas principales y segmentarias. Adenopatias mediastínicas pretraqueales e hiliares bilaterales sin cambios respeto a examen previo del 2010 Extenso compromiso intersticial difuso caracterizado por la presencia de areas en vidrio esmerilado y bronquiectasias sin cambios significativos trespecto a examen anterio No hay derrame pleural Corzazon de tamaño conservado

Impresión:
Examen negativo para TEP Enfermedad pulmonar difusa